TC de tórax
Hallazgos: Árbol traqueo bronquial principal permeable. Se aprecia una mejor insuflación de ambos campos pulmonares. Algunas de las opacidades pulmonares periféricas en vidrio esmerilado evidente en el estudio previo han desaparecido, y se han hecho evidentes áreas de relleno alveolar asociado a distorsión y dilatación de los lúmenes bronquiales, de distribución peribroncovascular en ambos lóbulos superiores, lóbulo medio y língula, escasos septos engrosados. Opacidades reticulares periféricas en lóbulo inferior derecho. No observo derrame pleural. Aorta torácica con calcificaciones parietales. Arteria pulmonar de calibre normal. Arterias coronarias con abundante calcificaciones. No observo derrame pericárdico. Corazón levemente aumentado de tamaño en forma difusa.
Impresión: Compromiso pulmonar difuso, sugerentes de focos migratorios de neumonia organizada, asociada a bronquiectasias, una posibilidad etiológica es la vasculitis. Ateromatosis coronaria y aórtica. No observo hallazgos categóricos de linfangitis carcinomatosa en este estudio.